Informe de TC de tórax

Descripción de hallazgos:
Moderado derrame pleural bilateral. Condensación subpleural basal bilateral asociada al derrame. Moderado enfisema pulmonar de predominio centrolobulillar. No se observan masas pulmonares. Pequeño nódulo pulmonar de 4 mm subpleural derecho. Ateromatosis aórtica. Corazón de tamaño normal. Esófago dilatado, con líquido en su interior, sin engrosamientos parietales visibles. Linfonodos hiliares y mediastínicos de tamaño normal. Lesión quística tiroidea derecha de 2,2 cm. El cartílago costal del 5° arco costal se observa con calcificación hipertrófica y leve aumento de partes blandas.

Impresión diagnóstica:
Derrame pleural bilateral asociado a condensación atelectásica. Enfisema pulmonar. Pequeño nódulo pulmonar derecho de aspecto tomográfico indeterminado. Ateromatosis aórtica. Lesión quística tiroidea derecha.